TC de tórax

Hallazgos:
Examen técnicamente adecuado, con buena opacificación de la arteria pulmonar y sus ramas. Defectos de llene centrales que comprometen parcialmente las ramas para los segmentos basales anteromedial, lateral y posterior del lóbulo inferior izquierdo y basal anterior del lóbulo inferior derecho. Condensación periférica heterogénea en que compromete de los segmentos basales lateral y posterior del lóbulo inferior izquierdo visualizado en examen previo, con leve menor tamaño y disminución del vidrio esmerilado. Otros pequeños focos de relleno alveolar periféricos en segmentos basales anterior, posterior y lateral del lóbulo inferior derecho, língula y segmento basal anteromedial del lóbulo inferior izquierdo. Tronco de la arteria pulmonar de 22 mm de diámetro. Leve dilatación ventricular derecha, en 4 cámaras mide 49 mm versus 45 mm del VI. No se observa trombos intracavitarios ni derrame pericárdico. Leve derrame pleural izquierdo, sin cambios. Derrame pleural laminar derecho. Resto del examen sin variaciones significativas.

Impresión:
Tromboembolismo pulmonar segmentario bilateral de aspecto agudo, asociado a unos signos de sobrecarga ventricular derecha. Focos de infarto - hemorragia língula y lóbulos inferiores, de predominio izquierdo. Resto sin cambios.